Hallazgos:
Árbol tráqueo bronquial principal permeable. No se observa imágenes de condensación. Nódulo de 3 mm en el segmento lateral del lóbulo medio (imagen 173). Nódulo de 5 mm en el segmento basal lateral del lóbulo inferior derecho (imagen 254). Lóbulo de la ácigos, variante anatómica. Superficies pleurales y pericardio sin alteraciones. Corazón de tamaño normal. Grandes vasos mediastínicos de trayecto y calibre normales. Placas de ateroma parcialmente calcificadas en el arco aórtico. No se observa linfonodos mediastínicos aumentados de tamaño. Esqueleto torácico sin lesiones destructivas evidentes. Secuelas de fracturas costales anteriores izquierdas. Disminución difusa de la densidad hepática, compatible con esteatosis.

Impresión:
Pequeños nódulos pulmonares derechos de naturaleza indeterminada.